HALLAZGOS:
Estudio limitado por artefacto de movimiento. Examen técnicamente adecuado, con buena opacificación de la arteria pulmonar y sus ramas. No se observan defectos de llene en el árbol arterial pulmonar compatible con trombos. Tronco de la arteria pulmonar de 23 mm de diámetro. Corazón de tamaño levemente aumentado, con relación VD/VI < 1. No se observa derrame pericárdico. Aorta de calibre normal. Linfonodos mediastínicos aumentados de tamaño, los mayores de 9 mm de diámetro menor a nivel paratraqueal derecho y subcarinal. Linfonodos hiliares de tamaño normal. No se observa derrame pleural. Árbol traqueo-bronquial principal permeable. Engrosamiento peribronquial difuso. Bandas de aspecto cicatricial en el segmento posterior del lóbulo superior derecho. Numerosos pequeños nódulos de distribución centrolobulillar y en árbol en brote, en el lóbulo medio, en el segmento basal posterior derecho, en la língula y en segmentos basales izquierdos. No se observan focos de condensación. Esqueleto torácico sin lesiones traumáticas o destructivas.

IMPRESIÓN:
Examen sin evidencia de tromboembolismo pulmonar. Signos de bronquiolitis en el lóbulo medio, segmento basal posterior derecho, língula y segmentos basales izquierdos, probablemente de origen inflamatorio-infeccioso. Bandas de aspecto cicatricial en el lóbulo superior derecho. Aumento del tamaño de linfonodos mediastínicos.